TOMOGRAFÍA COMPUTADA DE TÓRAX
HALLAZGOS: Árbol traqueo-bronquial principal permeable. Broncolitos calcificados en el lóbulo superior derecho. Mayor diminución del volumen pulmonar. Extenso compromiso intersticial fibrosante determinado por abundante panalización bilateral subpleural con gradiente ápico-basal, opacidades retículares y bronquiolectasias por tracción, que no ha variado significativamente respecto del control más reciente. Comparativamente con estudio previo se observan pequeños focos de opacidad en vidrio esmerilado, dos en la periferia del segmento apicoposterior del LSI y otros dos perobronquiales en el LSD. Los focos de condensación origen inflamatorio infeccioso que eran visibles en LM y LII en estudio de febrero de 2020, se han resuelto. No se observa nódulos sospechosos. Nódulos calcificados bilaterales, benignos. Enfisema paraseptal , estable. No se observa derrame pleural. Pericardio sin alteraciones. Corazón de tamaño normal. Placas ateromatosas calcificadas en aorta. Dilatación del arco aórtico de 35 mm, estable. Placas calcificadas en subclavia derecha y en vasos coronarios. Arteria pulmonar de 27 mm de calibre normal. No se observa adenopatías mediastínicas. Secuela de fractura consolidada del tercer arco costal anterior derecho.
IMPRESIÓN DIAGNÓSTICA: Enfermedad pulmonar intersticial difusa fibrosante, con patrón UIP, estable respecto a estudio de febrero de 2020. Han aparecido pequeños focos en vidrio esmerilado en lóbulos superiores indeterminados para neumonía covid 19, por lo que una infección por Sars Cov2 y otros diagnósticos diferenciales como exacerbación de su enfermedad de base, deben ser considerados. Dilatación del arco aórtico, estable. Ateromatosis aórtica, coronaria y de vasos supraaórticos.